TOMOGRAFÍA COMPUTADA DE TÓRAX
DESCRIPCIÓN DE HALLAZGOS: Vía aérea principal permeable. Ascenso diafragmático izquierdo, con atelectasia de gran parte del lóbulo inferior. Nódulos sólidos pulmonares bilaterales (más de 10), de distribución al azar, el mayor de 19 mm peribroncovascular en los segmentos basales del lóbulo inferior derecho. Bandas densas y calcificaciones en la región apical del lóbulo superior izquierdo, de aspecto cicatricial. No se observa derrame pleural. No se visualiza la vena yugular interna izquierda. Restantes vasos mediastínicos de calibre normal. Cámaras cardíacas de tamaño conservado. Linfonodos mediastínicos de tamaño normal. Esqueleto torácico sin lesiones destructivas.
IMPRESIÓN: Nódulos pulmonares bilaterales compatibles con implantes secundarios. Ascenso diafragmático izquierdo, posiblemente por parálisis diafragmática.